TC de tórax
Hallazgos: Árbol tráqueo-bronquial principal permeable. Grandes vasos mediastínicos de trayecto y calibre normal. Nódulo de 4 mm en el segmento superior del lóbulo inferior izquierdo (imagen 60). Nódulo de 4 mm en el segmento apicoposterior del lobulo superior izquierdo (imagen 44) Linfonodo paratraqueal superior derecho de 10mm en su eje corto. Linfonodo de 12 mm paratraqueal inferior izquierda y de 8 mm paratraqueal inferior derecha. Linfonodo hiliar derecho de 9 mm. No se observa derrame pleural. Corazón de tamaño normal. No observo alteraciones del esqueleto torácico.
Impresión: Nódulos pulmonares izquierdos de naturaleza indeterminada. Adenopatía mediastínica e hiliar derecha.